Informe de TC de tórax

Hallazgos:
Árbol tráqueo-bronquial principal permeable. Pulmones bien insuflados, sin imágenes de condensación ni nódulos sospechosos. Imagen quística de 10 mm en LSI. No se observa derrame pleural. No se observa linfonodos mediastínicos aumentados de tamaño. Grandes vasos mediastínicos de trayecto y calibre normal. Corazón de tamaño normal. pericardio sin alteraciones. Esófago sin alteraciones. Hemangioma en cuerpo vertebral de L1.

Impresión:
Examen sin hallazgos de significado patológico.